TC de tórax

Descripción de hallazgos:
Árbol traqueo-bronquial principal permeable, con engrosamiento difuso de las paredes bronquiales. No se observa focos de condensación ni nódulos pulmonares de carácter sospechoso. Numerosas opacidades nodulares centrolobulillares y algunos pequeños focos de vidrio esmerilado en ambos campos pulmonares, con mayor compromiso del lóbulo superior derecho y del segmento superior del lóbulo inferior derecho, algunas de ellas con el aspecto de árbol en brote. Leve enfisema pulmonar centrolobulillar, con imagen cistoídea de hasta 21 mm en el lóbulo inferior izquierdo. No se observa cavitaciones. Pericardio sin alteraciones. No se observa derrame pleural. Corazón de tamaño normal. Calcificación en vasos coronarios. Grandes vasos mediastínicos de calibre y trayecto normales. Placas ateromatosas calcificadas en el arco aórtico y aorta descendente. Calcificaciones en plano valvular aórtico y del anillo mitral. No se observan linfonodos mediastínicos mayores de 10 mm. Esqueleto torácico sin lesiones traumáticas ni infiltrativas evidentes. Cambios degenerativos en columna dorsal.

Impresión:
Opacidades centrolobulillares y pequeños focos en vidrio esmerilado de aspecto inflamatorio infeccioso. Dado su distribución pueden estar en contexto de infección por micobacterias. Leve enfisema pulmonar. Ateromatosis aortocoronaria.